TC de tórax

Descripción de hallazgos:
Vía aérea principal permeable. Pulmones adecuadamente insuflados, sin imágenes de condensación ni nódulos mayores de 5 mm. Superficies pleurales y pericardio sin alteraciones. Corazón de tamaño normal. Grandes vasos mediastínicos de trayecto y calibre normales. No se observa linfonodos mediastínicos mayores de 10 mm. Aumento de grosor de la pared del esófago en sus tercios medio y distal, con hipercaptación de la superficie mucosa. Esqueleto torácico sin lesiones traumáticas ni infiltrativas evidentes. Reservorio de quimioterapia en región pectoral derecha, con catéter con extremo distal en aurícula derecha.

Impresión:
Examen sin hallazgos sugerentes diseminación secundaria. Los hallazgos descritos a nivel del esófago inferior pueden ser de origen inflamatorio.